TOMOGRAFÍA COMPUTADA DE TÓRAX

HALLAZGOS:
Vía aérea principal permeable. Engrosamiento bronquial difuso. No se aprecia imágenes de condensación. Leve enfisema centroacinar y paraseptal. Áreas de vidrio esmerilado bilaterales de límites poco definidos, no confluentes y nodulos centrolobulillares, no presentes en control previo. Escasos focos de densidad reticulares intra lobulillares asociada a bronquiolectasias por tracción en los lóbulos inferiores y língula inferior, sin cambios. Los nódulos pulmonares derechos de no más de 4 mm, previamente descritos, no presentan cambios significativos. Superficies pleurales y pericardio sin alteraciones. Corazón de tamaño normal. Extensas calcificaciones de arterias coronarias. Cambios de cirugía de revascularización. Grandes vasos mediastínicos de trayecto y calibre normales. Placas calcificadas en arco de la aorta, aorta torácica descendente y en vasos supraaórticos. Como variante anatómica se identifica origen común de la arteria carótida izquierda y el tronco braquiocefálico. No se observa linfonodos mediastínicos mayores de 10 mm. No se aprecia lesiones óseas traumáticas ni destructivas. Amarres metálicos de estereotomía media indemnes.

IMPRESIÓN:
Signos de enfermedad pulmonar difusa con algunos elementos de fibrosis, no consistente con UIP. En relación al antecedente de uso de almohadas con plumas de ave, estas alteraciones son compatibles con Neumonitis por hipersensibilidad. Leve enfisema pulmonar. Ateromatosis aortocoronaria.